TC de tórax

Descripción de hallazgos:
Árbol traqueo-bronquial principal permeable. Signos de lobectomía inferior izquierda, con clips quirúrgicos a nivel del hilio, sin cmabios. Opacidades reticulares de aspecto cicatricial en língula, sin variaciones. Estabilidad en tamaño de los nódulos sólidos de 4 mm paracisural derecho (Imagen 59) y nódulo alargado de 6 mm en el segmento apicosposterior del LSI (imagen 55). Los nódulos en vidrio esmerilado en segmento ápico-posterior del LSI de 6 mm y 4 mm (Imagen 39 y 62) tampoco muestran variaciones. No han aparecido nuevos nódulos, ni imágenes de condensación. Superficies pleurales y pericardio sin alteraciones. Corazón y grandes vasos mediastínicos sin variaciones. No se observan linfonodos mediastínicos aumentados de tamaño. Las imágenes de abdomen superior muestran esteatosis hepática.

Impresión:
Estabilidad en número y tamaño de nódulos pulmonares en control.